Tomografía computada de tórax
Antecedentes: Compromiso de conciencia, sospecha de isquemia mesentérica.
Hallazgos: Vía aérea principal permeable. Tubo traqueal en posición alta, por sobre el nivel de las clavículas. Secreciones en el bronquio fuente izquierdo. Bronquiectasias cilíndricas y quísticas en lóbulo medio, língula y lóbulos inferiores. Engrosamiento difuso de paredes bronquiales. Atelectasia parcial de los lóbulos inferiores y atelectasias en banda en lóbulo medio y língula. Nódulo pulmonar sólido de 17 mm en el segmento basal lateral del lóbulo inferior derecho. Pequeño nódulo sólido peribronquiolar en el segmento apicoposterior de lóbulo superior izquierdo, de 5 mm. Trazas de enfisema centroacinar. Líquido pleural laminar bilateral. Grandes vasos mediastínicos permeables y de calibre conservado. Placas de ateroma parcialmente calcificadas parietales aórticas y en troncos supraaórticos. Corazón de tamaño aumentado, por dilatación del VI. Calcificación del anillo mitral. Aumento de grosor de las paredes del VI. Calcificaciones coronarias. No se observa derrame pericárdico. Linfonodos mediastínicos normales. Sonda enteral con extremo distal en el esófago distal. Acuñamiento y esclerosis de cuerpos vertebrales dorsales medios e inferiores. Catéter yugular derecho con extremo distal en vena cava superior.
Impresión: Atelectasias bibasales. Bronquiectasias bilaterales. Nódulo pulmonar del lóbulo inferior derecho, que puede corresponder a una lesión neoplásica. Ateromatosis aortocoronaria. Dilatación e hipertrofia ventricular izquierda. Tubo traqueal y sonda enteral en posición alta. Fracturas vertebrales múltiples.